INFORME DE TC DE TÓRAX
HALLAZGOS: Árbol tráqueo-bronquial principal permeable, con escasas secreciones en la tráquea. Algunas bronquiectasias cilíndricas basales posteriores derechas. No se observa imágenes de condensación ni nódulos mayores de 5 mm. Múltiples nódulos pulmonares bilaterales calcificados, benignos especialmente en el lóbulo superior izquierdo. Atelectasia parcial de los segmentos apicoposterior y lingular del lóbulo superior izquierdo. Áreas de retículo intralobulillar periosteofíticas y un quiste pulmonar de 20 mm en el segmento basal medial del LID. Leve enfisema centrolobulillar. Tenue patrón de atenuación en mosaico en el pulmón izquierdo, con menor número de estructuras vasculares en las áreas hipodensas y leve engrosamiento bronquial. Superficies pleurales y pericardio sin alteraciones. Corazón aumentado de tamaño. Leve dilatación de la aorta ascendente, mide 41 mm de diámetro transverso. Resto de los grandes vasos mediastínicos de trayecto y calibre normales. Placas de ateroma calcificadas en el arco aórtico. Derrame pericárdico leve. No se observa linfonodos mediastínicos aumentados de tamaño. Esqueleto torácico sin lesiones destructivas ni infiltrativas evidentes. Aumento de la cifosis dorsal y cambios degenerativos vertebrales y discales multisegmentarios. Pequeña hernia hiatal por deslizamiento. Aumento difuso de la glándula tiroides, con calcificaciones en el lóbulo izquierdo. Imágenes nodulares densas corticales renales izquierdas de hasta 17 mm, parcialmente visibles en este estudio.
IMPRESIÓN: Leve enfisema pulmonar. Algunas bronquiectasias basales derechas. Signos de bronquiolitis constrictiva del pulmón izquierdo. Cardiomegalia y leve dilatación de la aorta ascendente. Ateromatosis aórtica. Bocio. Hernia hiatal. Imágenes nodulares renales izquierdas, que pueden ser mejor caracterizadas con estudio abdominal contrastado.